Informe de TC de tórax
Antecedentes clínicos: Shock séptico de foco no precisado. Compromiso de conciencia. VIH. Criptococosis diseminada.
Hallazgos: Tubo traqueal bien situado. Extensas opacidades de relleno alveolar de distribución central bilateral que puede corresponder a edema pulmonar Moderado derrame pleural bilateral. Mínimo neumotórax derecho. Grandes vasos del mediastino y corazón de aspecto tomográfico normal. Linfonodos mediastínicos levemente aumentados de tamaño. Leve derrame pericárdico.